DESCRIPCIÓN DE HALLAZGOS: Árbol traqueo-bronquial principal permeable. Pulmones adecuadamente insuflados, no se observa imágenes de condensación. Opacidades nodulares en vidrio esmerilado en segmento posterior del LSD (imagen 203) y en LID (imagen 228 y 244), no mayores de 6 mm. Banda atelectásica en segmento lingular. Superficies pleurales y pericardio sin alteraciones. Corazón de tamaño normal. Grandes vasos mediastínicos de trayecto y calibre normales. El tronco de la arteria pulmonar mide 29 mm. Relación VD/VI<1. No se observan linfonodos mediastínicos aumentados de tamaño. Esqueleto torácico sin lesiones traumáticas ni infiltrativas evidentes. Espondilosis dorsal.
IMPRESIÓN DIAGNÓSTICA: Pequeñas opacidades en vidrio esmerilado derechas inespecíficas